TC de tórax
Hallazgos: Árbol tráqueo-bronquial principal permeable. No se observan signos de condensación. Linfonodos cisurales sin variaciones. Persiste nódulo de 6 mm en segmento medial del lóbulo medio visto en examen previo (imagen 93), además de pequeño nódulo de 3 mm en el segmento lateral del lóbulo medio (imagen 99). Tres nódulos en el lóbulo inferior derecho, dos de 4 y uno de 6 mm de similar tamaño que en examen previo (imágenes 146, 150, 160). Persiste pequeño nódulo periférico del lóbulo superior derecho mide 3 mm. No se observa derrame pleural ni pericárdico. No se observan linfonodos mediastínicos aumentados de tamaño. Grandes vasos mediastínicos de trayecto y calibre normal. Se ha retirado el catéter de reservorio de quimioterapia. No se observan lesiones óseas traumáticas ni destructivas. Espondilosis toraco-lumbar. Cambios degenerativos de columna lumbar alta.
Impresión: Nódulos pulmonares menores a 10 mm visibles desde el año 2012 sin cambios. Espondilosis toraco-lumbar.